Tomografía computada de tórax

Hallazgos:
El árbol traqueo principal se observa permeable. Las estructuras vasculares mediastínicas no presentan alteraciones. Ganglios mediastinicos e hiliares izquierdos calcificados. Calcificaciones en arterias coronarias. Cámaras cardíacas de tamaño normal. Nodulos pulmonares solidos y nodulos pulmonares calcificados bilaterales sin cambios. Dos focos de atenuación en vidrio esmerilado en el segmento apical del lóbulo superior derecho, uno de ellos subpleural de aproximadamente 14 mm de diámetro y otro en situación más central de aproximadamente 9 mm de diámetro, sin cambios, Nodulo con atenuación en vidrio esmerilado en el segmento apicoposterior del lobulo superior izquierdo, discretamente mayor en su diámetro. Medía 9 mm y actualmente mide 12 mm.